INFORME DE TC DE TÓRAX

HALLAZGOS:
Árbol traqueo-bronquial principal permeable. Nódulos y masas en el lóbulo inferior derecho, al menos ocho, dos de ellas cavitadas, la mayor mide 70 x 88 mm en el eje axial con extensión hiliar ipsilateral. Otros dos nódulos de 6 mm en lóbulo medio y língula. La lesión de mayor tamaño rodea los bronquios intermediario, para el lóbulo medio y el lóbulo inferior derecho. Disminuye levemente de calibre el bronquio intermediario. También rodea los vasos pulmonares para estos mismos lóbulos Moderado enfisema paraseptal y centrolobulillar. Superficies pleurales y pericardio sin alteraciones. Corazón de tamaño normal. Grandes vasos mediastínicos de trayecto y calibre normales. Ateromatosis aórtica y de arterias coronarias. No se observan linfonodos mediastínicos o hiliares izquierdos aumentados de tamaño. Esqueleto torácico sin lesiones traumáticas ni infiltrativas evidentes.

IMPRESIÓN:
Nódulos y masas pulmonares derechas, la mayor de ellas con extensión hiliar, de aspecto neoplásico. Moderado enfisema pulmonar. Ateromatosis aórtica y de arterias coronarias.